Informe de TC de tórax
Hallazgos: Árbol traqueo-bronquial principal permeable, con incurvación de la tráquea a derecha. Múltiples imágenes quísticas bilaterales con aspecto de panal que muestran un gradiente ápico-basal, asociadas a bronquiectasias por tracción bibasales y retículo subpleural bilateral. Además, se observa algunos focos de vidrio esmerilado bilaterales peribroncovasculares, mayores en el tercio medio de ambos pulmones. No se observa nódulos sospechosos. Superficies pleurales y pericardio sin alteraciones. Corazón de tamaño normal. A calcificaciones en arterias coronarias. Grandes vasos mediastínicos de trayecto y calibre normales. Placas de ateroma calcificadas en arco aórtico, troncos supraaórticos, y aorta descendente. Linfonodo paratraqueal inferior derecho de 12 mm. Cambios degenerativos multisegmentarios de la columna torácica, no se observa lesiones infiltrativas. Acentuados cambios degenerativos en el hombro derecho. Lesión quística lobulada la cabeza pancreática de aproximadamente 9 cm. Pequeño quiste hepático en el segmento IV.
Impresión: Enfermedad pulmonar difusa fibrosante con patrón consistente con UIP. Focos de vidrio esmerilado bilaterales, que pueden traducir compromiso inflamatorio sobreagregado. Ateromatosis calcificada aortocoronaria. Adenopatía paratraqueal derecha.